TC DE TÓRAX
HALLAZGOS: Tráquea y bronquios fuentes permeables. Ocupación por contenido hipodenso del bronquio para el lóbulo medio. Disminución de volumen del pulmón derecho, especialmente a expensas del lóbulo medio y del lóbulo inferior. Ascenso del hemidiafragma derecho. Han aparecido extensas áreas de relleno alveolar en el lóbulo superior derecho. También se observan focos de relleno alveolar en el lóbulo medio y en los segmentos basales del lóbulo inferior derecho. Leve engrosamiento septal pulmonar derecho. Se han resuelto las condensaciones pulmonares izquierdas, persistiendo en su lugar tenues opacidades en vidrio esmerilado peribroncovasculares. Fenómenos atelectásicos en el segmento basal posterior del lóbulo inferior izquierdo. Leve enfisema paraseptal y centrolobulillar de predominio en los lóbulos superiores. Ya no son evidentes las colecciones hidroaéreas del hemitórax derecho previamente descritas. Material lineal hiperdenso en el lóbulo medio, posiblemente postquirúrgico. Leve derrame pleural derecho, con densidad de líquido. No se observa neumotórax. Grandes vasos mediastínicos de trayecto y calibre conservados. Calcificaciones aórticas y en troncos supraaórticos. Corazón de tamaño normal. Catéter central derecho con extremo en vena cava superior. Linfonodos mediastínicos paraesofágicos derechos, de hasta 12 mm en el eje menor. Aumento de densidad de las partes blandas de la pared torácica derecha asociado a leve enfisema. Esqueleto torácico sin lesiones destructivas.
IMPRESIÓN DIAGNÓSTICA: Extensos focos de condensación pulmonares derechos, en el lóbulo superior no presentes en examen previo. Leve enfisema pulmonar. Leve derrame pleural derecho. Enfisema de partes blandas de la pared torácica.